Descripción de hallazgos:
Árbol traqueo-bronquial principal permeable. Pulmones moderadamente insuflados, con pequeños focos en vidrio esmerilado en ambos lóbulos superiores y en segmento superior y basal posterior derechos. Escasas opacidades reticulares bilaterales periféricas. Opacidades bibasales en vidrio esmerilado, que respetan el margen pleural, probablemente por hipoinsuflación. Superficies pleurales y pericardio sin alteraciones. Corazón de tamaño normal. Calcificaciones valvulares y coronarias. Grandes vasos mediastínicos de trayecto y calibre normales. La aorta ascendente mide 34mm y presenta escasas calcificaciones parietales; su porción descendente mide 35mm y muestra calcificaciones multisegmentarias de mayor cuantía. El tronco de la arteria pulmonar mide 26mm. Múltiples adenopatías mediastínicas, supraclaviculares y axilares derechas de hasta 17mm. Esqueleto torácico sin lesiones. Incidentalmente se observan cálculos calcificados en vesícula biliar y disminución de tamaño y grosor parenquimatoso de ambos riñones.

Impresión:
Enfermedad ateromatosa Aorto-coronaria Opacidades pulmonares en vidrio esmerilado, probablemente de origen inflamatorio-infeccioso, con escasos elementos de fibrosis. Colelitiasis. Atrofia renal bilateral